Hallazgos:
Válvula aórtica con calcificación severa de sus velos alcanzando score de 3893 unidades (umbral para estenosis severa sobre 2000 unidades). Calcificación coronaria severa, con score de 600 UA. Dilatación de la aorta ascendente tubular que alcanza diámetro de 52 mm. No observo calcificación parietal de la aorta ascendente. No hay contacto directo de la cara interna del esternón con estructuras cardíacas o vasculares mayores.

Impresión:
Esclerosis cálcica avanzada de válvula aórtica, con grado de calcificación que apoya diagnóstico de estenosis severa. Calcificación severa arterias coronarias. Dilatación de aorta ascendente.